INFORME DE TC DE TÓRAX
DESCRIPCIÓN DE HALLAZGOS: Sospecha de tromboembolismo pulmonar, paro cardiorrespiratorio recuperado sin etiología clara. Se compara con examen del 30 de agosto de 2019. Hallazgos. Adecuado contraste de la arteria pulmonar y sus ramas, no se observa defectos de lleno sugerentes de trombos. Tronco arterial pulmonar de calibre normal. Corazón de tamaño conservado. No se observa derrame pericárdico. Restantes vasos del mediastino sin cambios. No se observaron adenopatías. Tiroides aumentada de tamaño, con nódulo endotorácico a izquierda. Derrame pleural laminar bilateral. Densas calcificaciones en la pleura a derecha. Vía aérea principal permeable. Tubo traqueal a 37 mm de la carina. Engrosamiento difuso de las paredes bronquiales. Algunos tapones mucosos de la vía aérea distal en lóbulos inferiores. No se observa focos de condensación. Signos de lobectomía superior derecha. Bandas atelectásicas bilaterales. Catéter yugular izquierdo con extremo distal en vena cava superior. Fracturas levemente desplazadas del 2do al 7mo arcos costales anteriores bilaterales. No se observa lesiones óseas de carácter infiltrativo. Leve ascitis.
IMPRESIÓN: Sin evidencia de tromboembolismo pulmonar. Fracturas costales anteriores bilaterales de aspecto reciente, sin desplazamiento significativo. Derrame pleural laminar bilateral. Resto sin cambios.